TC de tórax
Hallazgos: Tráquea y bronquios principales permeables. Pulmones bien insuflados, presentan compromiso difuso caracterizado por engrosamiento septal, opacidad reticular fina intralobulillar de distribución preferente periférica y basal y focos lobulillares de aumento de la densidad en vidrio esmerilado. No observo nódulos o masas sospechosas. No se demostró adenopatías mediastínicas. Corazón y los grandes vasos son de calibre y trayecto normal, escasas calcificaciones de arterias coronarias. No hay derrame pleural ni derrame pericárdico. No se demostró lesiones óseas destructivas.
Impresión: Sin evidencia de diseminación torácica. Enfermedad pulmonar difusa, de patrón no consistente con UIP. Pequeños focos en vidrio esmerilado bibasales probablemente de etiología inflamatoria - infecciosa.